Tomografía computada de tórax
Antecedentes clínicos: No indicados en la orden médica. No se cuenta con exámenes previos. Paciente refiere sospecha de TBC.
Descripción de hallazgos: Vía aérea principal permeable. No se observa nódulos ni engrosamientos parietales traqueales. No se identifica focos de condensación ni nódulos pulmonares sospechosos. Superficie pleural lisa, sin derrame. Grandes vasos mediastínicos permeables y de calibre normal. Corazón de tamaño normal, sin derrame pericárdico. No se observa adenopatías mediastínicas o hiliares. No se identifica lesiones óseas traumáticas o destructivas en el esqueleto torácico.
Impresión: Sin hallazgos patológicos.